Tomografía computada de tórax
Hallazgos: Vía aérea principal permeable. La masa del lóbulo superior izquierdo, en su aspecto superior, ha disminuido de tamaño respecto a estudio previo, a nivel del arco aórtico actualmente mide 40 x 15 mm. (previamente 60 x 23 mm.). También se observa leve disminución de tamaño en su componente adyacente al hilio pulmonar izquierdo y en su extensión al mediastino. Han aparecido opacidades en vidrio esmerilado difusas de distribución en parche en el pulmón izquierdo, con algunas áreas de consolidación peribroncovascular en relación a la lesión principal. Respecto al examen previo han aumentado de tamaño algunos nódulos pulmonares, en el segmento medial del lóbulo medio se observa un nódulo de 5 mm. (previo 3 mm.) y basal antero-medial del lóbulo inferior izquierdo de 4 mm. (previo 2 mm.). Arteria pulmonar de calibre normal a nivel del tronco y sin variaciones. Aorta permeable y de calibre normal. Como variante anatómica la arteria subclavia derecha tiene un origen aberrante con curso retro-esofágico. No observo linfonodos hiliares ni mediastínicos a derecha mayores de 10 mm. Corazón de tamaño normal. No se observa derrame pleural ni neumotórax. Reservorio de quimioterapia con catéter subclavio izquierdo, con extremo en vena cava superior.
Impresión: Disminución de tamaño de masa pulmonar izquierda respecto a examen previo. Vidrio esmerilado y condensación pulmonar en relación a la lesión principal con aspecto de cambios post.-actínicos. Nódulos pulmonares bilaterales, algunos de mayor tamaño que en examen previo.